INFORME DE TC DE TÓRAX

HALLAZGOS:
Prótesis mamarias. Árbol traqueobronquial principal permeable. Pulmones adecuadamente insuflados, sin nódulos mayores de 4mm, ni imágenes de condensación. Superficies pleurales y pericardio sin alteraciones. Corazón de tamaño normal. Grandes vasos mediastínicos de trayecto y calibre conservado. No se observan linfonodos mediastínicos aumentados de tamaño. Esqueleto torácico sin lesiones.

IMPRESIÓN DIAGNÓSTICA:
Examen sin hallazgos patológicos.